Informe de TC de tórax
Hallazgos: Vía aérea principal permeable. No se observa focos de condensación. Las opacidades en vidrio esmerilado en el lóbulo superior derecho y los nódulos centrolobulillares bilaterales se han resuelto. Los nódulos pulmonares de distribución aleatoria que han estado control permanecen estables en tamaño y número. No se observa derrame pleural. Superficie pleural lisa. Grandes vasos mediastínicos permeables y de calibre conservado. Corazón de tamaño normal, no se observa derrame pericárdico. Linfonodos mediastínicos e hiliares de tamaño normal. Esqueleto torácico sin lesiones infiltrativas.
Impresión: Resolución de los signos inflamatorios bronquiales bilaterales. Nódulos pulmonares bilaterales en control, estables.